TOMOGRAFÍA COMPUTADA DE TÓRAX
ANTECEDENTES: Síndrome febril en estudio. Sepsis de foco no precisado. HALLAGOS: Vía aérea principal permeable. Ascenso del hemidiafragma derecho. Opacidades en vidrio esmerilado pulmonares bilaterales de distribución en parche y predominio central, mayores en los lóbulos inferiores. Fenómenos atelectásicos en los lóbulos inferiores. Pequeño nódulo calcificado en el lóbulo medio, benigno. Actualmente no se identifican los nódulos en vidrio esmerilado previamente descritos. Derrame pleural laminar izquierdo. Grandes vasos mediastínicos de calibre normal, con placas de ateroma parietales aórticas calcificadas. Corazón de tamaño normal. Calcificaciones en arterias coronarias. Linfonodos mediastínicos de tamaño normal.
IMPRESIÓN DIAGNÓSTICA: Opacidades en vidrio esmerilado pulmonares bilaterales que en el contexto sugiere infección por germen oportunista, también considerar reacción a fármacos en el diagnostico diferencial. Derrame pleural laminar izquierdo. Ateromatosis cálcica aórtica y de arterias coronarias.